Descripción de hallazgos: Examen técnicamente limitado, con buena opacificación de la arteria pulmonar principal y menor densidad de contraste hacia ramas mas distales, y artefacto de movimiento. No se observan defectos de llene en el árbol arterial pulmonar compatibles con trombos. Tronco de la arteria pulmonar de 21 mm de diámetro. Cámaras cardiacas de tamaño conservado, con relación VD/VI < 1. Grandes vasos mediastínicos sin alteraciones. Adenopatía perihiliar izquierda de hasta 15 mm de diámetro menor. Leve-moderado derrame pleural a derecha, y laminar a izquierda. Las superficies pleurales y pericardio sin alteraciones. Árbol traqueo-bronquial principal permeable. Atelectasias subsegmentarias bibasales. Múltiples nódulos pulmonares bilaterales, de hasta 21 mm el de mayor tamaño en la base pulmonar izquierda. También existe engrosamiento septal, ya conocido en la base izquierda y en la língula. Esqueleto torácico sin lesiones traumáticas ni infiltrativas evidentes. Reservorio de quimioterapia a derecha, con extremo de su catéter en aurícula derecha.
Impresión diagnóstica: Examen sin evidencias de tromboembolismo pulmonar en las principales ramas de la arteria pulmonar. Leve-moderado derrame pleural a derecha, y laminar a izquierda. Múltiples nódulos pulmonares asociados a engrosamiento septal descrito ya conocidos. Adenopatía perihiliar izquierda